Tomografía computada de tórax

Descripción de hallazgos:
Examen técnicamente adecuado, con buena opacificación de la arteria pulmonar y sus ramas. No se observan defectos de llene en el árbol arterial pulmonar. Tronco de la arteria pulmonar de 25 mm de diámetro. Cámaras cardiacas de tamaño conservado, con relación VD/VI < 1. Grandes vasos mediastínicos de calibre y trayecto conservados. Placas de ateroma calcificadas aórticas. No se observan linfonodos mediastínicos aumentados de tamaño. Superficies pleurales y pericardio sin alteraciones. Árbol traqueo-bronquial principal permeable. No observo imágenes de condensación. Nódulo pulmonar de 6 mm, subpleural en segmento basal lateral del lóbulo inferior izquierdo, inespecífico. Tenue retículo subpleural basal posterior, posiblemente por hipoinsuflación. Mínimo enfisema paraseptal y centroacinar en lóbulos superiores. Hernia diafragmática posterior izquierda con contenido adiposo, no complicada. Esqueleto torácico sin lesiones.

Impresión diagnóstica:
Examen sin evidencias de tromboembolismo pulmonar. Mínimo enfisema pulmonar. Ateromatosis aórtica.